Hallazgos: Persiste engrosamiento de los bronquios principales y segmentarios. Secreciones bronquiales. Las imágenes nodulares superiores bilaterales ya no se observan. El nódulo apical izquierdo ha desaparecido. Persisten pequeños granulomas derechos y bandas atelectásica. Adyacente a la cisura mayor izquierda se aprecia un nódulo de 2-3 mm que puede corresponder a un linfonodo, y que no presenta cambios. No se observan imágenes de condensación en el parénquima pulmonar. Superficies pleurales y pericardio sin alteraciones. Corazón de tamaño normal. Grandes vasos mediastínicos de trayecto y calibre normales. Ateromatosis aórtica. No se identifican linfonodos mediastínicos aumentados de tamaño. Se identifican dos nódulos en el lóbulo tiroideos que impresionan de menor tamaño que en examen previo. .
Impresión: Regresión de nódulos pulmonares visibles en estudio previo. Pequeño nódulo en relación a la cisura mayor izquierda, sin cambios. Ateromatosis aórtica Nódulos tiroideos